TC de tórax

Hallazgos:
Árbol traqueo-bronquial principal permeable. Nódulos sólidos de 4 mm en lóbulo superior derecho (imagen 68, 127). Superficies pleurales y pericardio sin alteraciones. Corazón de tamaño normal. Grandes vasos mediastínicos de calibre y trayecto conservado. No se observan adenopatías mediastínicas. Algunos cambios degenerativos en columna dorsolumbar. No se observan lesiones óseas infiltrativas evidentes.

Impresión diagnóstica:
Nódulos pulmonares de naturaleza indeterminada.